Tomografía computada de tórax
Hallazgos: Árbol tráqueo bronquial principal permeable. Grandes vasos mediastínicos de trayecto y calibre normal. Persiste nódulo pulmonar de 5 mm en el segmento lingular inferior, sin cambios respecto a examen previo. Ha aparecido una opacidad peribronquial de 11 mm, en su eje mayor, de contornos parcialmente definidos, en el segmento basal lateral del lóbulo inferior derecho de aspecto indeterminado. Además se observa un pequeño foco en vidrio esmerilado basal derecho y tenues opacidades peribronquiales en el LII. No se identifican focos de condensación. No se observa derrame pleural ni neumotórax. No se observan linfonodos mediastínicos menores de 10 mm. Corazón de tamaño normal. Reservorio de quimioterapia en hemitórax derecho, con extremo distal del catéter en aurícula derecha.
Impresión: Opacidades peribronquiales escasas en ambos lóbulos inferiores, posiblemente inflamatorias. Pequeño nódulo lingular sin cambios respecto a examen previo.